Hallazgos:
Árbol tráqueo bronquial principal permeable. Se observan múltiples masas y nódulos pulmonares bilaterales con distribución azarosa, los de mayor tamaño en el segmento superior del LID y en el segmento antero medial del LII, ambos de 32 mm. Destaca en relación a la base pulmonar izquierda un nódulo que contacta la pleura, sin un plano de clivaje, hallazgo que puede estar en el contexto de un compromiso pleural secundario. Corazón aumentado de tamaño. Grandes vasos mediastínicos, sin alteraciones. El tronco de la arteria pulmonar mide 31 mm. Placas ateromatosas calcificadas parietales en aorta y origen de la arteria subclavia izquierda. Leve derrame pericárdico. Derrame pleural bilateral, asociado a atelectasia pasiva del segmento basal posterior del lóbulo inferior izquierdo. Adenopatías hiliares, de hasta 19 mm en hilio derecho. No se observan linfonodos mediastínicos mayores de 10 mm Esqueleto torácico sin lesiones traumáticas ni destructivas evidentes. Marcapasos bicameral, con electrodos continuos y extremos distales en aurícula y ventrículo derecho. En relación a la región pectoral izquierda, se observa ausencia de tejido mamario, cambios en contexto post quirúrgico.

Impresión:
Múltiples nódulos pulmonares bilaterales de distribución azarosa, compatibles con implantes secundarios. Adenopatías hiliares derechas. Derrame pleural bilateral leve. Cardiomegalia. Leve derrame pericárdico. Ateromatosis aórtica.